Hallazgos: Árbol tráqueo-bronquial principal permeable, con acumulos de secreciones en traquea y bronquios principales. Grandes vasos mediastínicos de trayecto y calibre normal. Pulmones moderadamente insuflados. Escaso enfisema paraseptal en segmento apical de lóbulo superior derecho. Numerosos nódulos pulmonares, algunos calcificados, bilaterales, menores de 3mm. No se observa derrame pleural. No se observa linfonodos mediastínicos aumentados de tamaño. Corazón de tamaño normal.
Impresión: Mínimo enfisema paraseptal derecho Pequeños nodulos pulmonares inespecíficos.